Tomografía computada de tórax

Antecedentes:
Disnea.

Hallazgos:
Tráquea y bronquios permeables. No se observan focos de condensación o nódulos mayores de 5 mm. Gran hernia hiatal con el estómago, parte del colon transverso y el páncreas en el tórax. Atelectasia pasiva del parénquima pulmonar adyacente. Superficies pleurales normales. Aorta torácica y arteria pulmonar de calibre conservado. Corazón de tamaño normal. Linfonodos mediastínicos e hiliares sin alteraciones. Estructura ósea sin lesiones.

Impresión:
Gran hernia hiatal. Atelectasia pasiva pulmonar secundaria.